Tomografía computada de tórax

Hallazgos:
Vía aérea principal permeable. No se observa focos de condensación ni nódulos sospechosos. Pequeño nódulo calcificado en el lóbulo superior derecho, benigno. Atelectasia del segmento lateral del lóbulo medio. No se observa derrame pleural. Grandes vasos mediastínicos permeables. Aumento de calibre del tronco de la arteria pulmonar, mide 35 mm. Corazón de tamaño normal. No se observa derrame pericárdico. Calcificaciones coronarias. No se observa adenopatías. Linfonodo axilar derecho de 14 mm, inespecífico. Alteración difusa de la densidad ósea, con imágenes osteolíticas y escleróticas, algunas fracturas costales derechas en distinto estadio de evolución y disminución de altura de cuerpos vertebrales dorsales inferiores multisegmentarios.

Impresión:
Dilatación del tronco de la arteria pulmonar. Ateromatosis coronaria. Compromiso óseo difuso de aspecto secundario, según lo descrito.